Tomografía computada de tórax
Hallazgos: Tráquea y bronquios principales permeables. Pulmones bien insuflados, sin imágenes de condensación. No se observa nódulos sospechosos. Imagen quística aérea en segmento posterior del lóbulo superior derecho, sin cambios. Retracciones pleurales apicales de aspecto cicatricial, sin cambios. No se observa derrame pleural. Pericardio sin alteraciones. Corazón de tamaño normal. Grandes vasos mediastínicos de trayecto y calibre normales. Pequeña dilatación sacular con calcificaciones parietales en arco aórtico, sin cambios significativos. No se observa linfonodos medistínicos mayores de 10 mm. Pequeños linfonodos en cadena mamaria derecha de 4 mm, sin cambios. Reservorio en región pectoral derecha con catéter con extremo distal insinuado en aurícula derecha. No se observa lesiones óseas traumáticas ni destructivas. Leve espondilosis dorsal.
Impresión: Examen sin evidencia de metástasis de primario conocido y sin cambios significativos en comparación con estudio previo.